TC de tórax

Descripción de hallazgos:
Escasa opacificación con contraste en el territorio arterial pulmonar, en estas condiciones no identifico defecto de llene. El tronco de la arteria pulmonar es de calibre normal. La aorta torácica de calibre normal, con ateromatosis parietal. Árbol traqueo bronquial principal permeable. Fenómenos atelectásicos en ambos lóbulos inferiores. Derrame pleural laminar a izquierda. Nódulo no calcificado de 7 mm en el segmento posterior del lóbulo superior izquierdo. Mínimo enfisema centrolobulillar en lóbulos superiores.

Impresión:
Ateromatosis aórtica. Pequeño nódulo pulmonar a izquierda. Leve enfisema. Leve derrame pleural izquierdo. Atelectasias pulmonares bilaterales.